Tomografía computada de tórax
Hallazgos: Árbol tráqueo-bronquial principal permeable. Grandes vasos mediastínicos de trayecto y calibre normal. Pulmones bien insuflados, sin focos de condensación. Nodulo calcificado de 2mm en el segmento posterior del lóbulo superior derecho. Nódulo de 4 mm en el segmento basal anterior del LID. No se observa derrame pleural. No se observa linfonodos mediastínicos aumentados de tamaño. Corazón de tamaño normal. Varices esofágicas.
Impresión: Nódulo de naturaleza indeterminada en el lóbulo inferior derecho.